Informe de TC de tórax

Hallazgos:
Árbol traqueo-bronquial principal permeable. Pulmones adecuadamente insuflados, sin imágenes de condensación. Nódulo pulmonar solido de 6 mm en segmento superior de LII, adosado a la cisura (imagen 118). Superficies pleurales sin alteraciones. Corazón de tamaño normal. Pericardio sin alteraciones. Grandes vasos mediastínicos de calibre normales. Como variante anatómica se observa arteria subclavia derecha aberrante y cisura accesoria de la vena ácigos. No se observan linfonodos mediastínicos aumentados de tamaño. Esqueleto torácico sin lesiones.

Impresión:
Examen sin signos de diseminación macroscópica de su patología de base. Nódulo pulmonar izquierdo con aspecto de linfonodo intrapulmonar.